Descripción de hallazgos: Leve disminución de calibre de la tráquea en la región subglótica, sin una estenosis focal significativa. Tráquea torácica y bronquios principales permeables. Atelectasia prácticamente completa de los segmentos basales de ambos lóbulos inferiores en relación a moderado derrame bibasal, donde no se demuestra loculación ni realce en las hojas pleurales. Aorta torácica de calibre normal. El tronco de la pulmonar mide 33 mm. Corazón de tamaño normal. No hay alteraciones del pericardio. Vía venosa izquierda con extremo distal en vena cava superior. Pequeños nódulos tiroideos bilaterales.
Impresión diagnóstica: Atelectasia de segmentos basales de ambos lóbulos inferiores. Derrame pleural bibasal.